Informe de TC de tórax

Hallazgos:
Árbol traqueobronquial principal permeable. Secreciones en bronquio intermedio y bronquio fuente izquierdo. Engrosamiento e irregularidad de las paredes bronquiales bilateral. No se observa focos de condensación ni nódulos mayores de 6 mm. Leve retículo periférico mayor en lóbulos inferiores, asociado a bronquiolectasias por tracción. No se observa panal. Mínimo enfisema paraseptal y centrolobulillar. Atelectasia parcial del lóbulo medio. Disminución de la densidad del parénquima pulmonar constituyendo un tenue patrón en mosaico, con menor cantidad estructuras vasculares en las zonas hipodensas. Superficies pleurales y pericardio sin alteraciones. Corazón aumentado de tamaño, con crecimiento de la aurícula izquierda. Ateromatosis cálcica de arterias coronarias. La aorta ascendente alcanza hasta 40 mm de diámetro. Restantes vasos mediastínicos de calibre normal. Ateromatosis cálcica de la raíz aórtica, arco aórtico y aorta descendente. No se observa adenopatías mediastínicas. Esqueleto torácico sin lesiones traumáticas ni destructivas. Nódulo tiroideo derecho de 14 mm. Pequeña hernia hiatal por deslizamiento. Nódulos hipodensos renales bilaterales de aspecto quístico, el mayor exofítico a izquierda de 49 mm. Algunos divertículos en colon descendente, sin signos de complicación.

Impresión:
Algunos signos de bronquiolitis constrictiva. Enfermedad pulmonar intersticial leve, con escasos elementos de fibrosis. Mínimo enfisema pulmonar. Leve dilatación de aorta ascendente. Ateromatosis cálcica aortocoronaria. Cardiomegalia.